ANTECEDENTES CLINICOS: Tabaco 80 cigarrillos al día. Aumento de la densidad del parénquima de ambos pulmones, con patrón de atenuación en vidrio esmerilado, sin predominio en el eje cráneo caudal ni axial. El compromiso es parchado, con áreas de respeto. Se asocia a densidades centrolobulillares e imágenes de enfisema centrolobulillar y paraseptal. IEn el lumen del bronquio fuente derecho se observa una imagen nodular con densidad de partes blandas de 4 mm, adosada a la pared posterior que probablemente corresponde a un acumulo de secreciones. No se observa imágenes de atrapamiento aéreo. El árbol traqueo bronquial principal se observa permeable. Las estructuras vasculares no presentan alteraciones, salvo algunas placas calcificadas en las paredes aórticas. Calcificaciones en arterias coronarias. Cámaras cardíacas de tamaño normal. No se observa derrame pleural.
Impresión diagnóstica: Los hallazgos descritos son compatibles con enfermedad pulmonar relacionada al tabaco (RB-ILD o DIP). Ateromatosis cálcica aórtica y coronaria.